Informe de TC de tórax
Hallazgos: Árbol traqueo-bronquial principal permeable. Han aparecido opacidades nodulares centrolobulillares con patrón de árbol en brote en ambos campo pulmonares, asociado a focos de aumento de atenuación en vidrio esmerilado y escasos de relleno alveolar periféricos. Areas de mosaico de perfusion presentes en lóbulo medio, língula y segmentos apicales de los lóbulos inferiores. Persisten signos de enfermedad intersticial fibrosa con áreas de retículo, bronquiolectasias por tracción y vidrio esmerilado de los lóbulos inferiores y segmento apical del lóbulo superior derecho. La progresión es difícil de evaluar dado el cuadro agudo sobreagregado. Pequeños nódulos pulmonares sólidos de hasta 3.5 mm en segmento basal anterior del lóbulo inferior derecho, calcificados. Engrosamiento septal y del intersticio peribroncovascular. No se observa derrame pleural. Crecimiento auricular izquierdo. Grandes vasos mediastínicos de trayecto y calibre normales. Tronco de arteria pulmonar de 28 mm. Aorta ascendente mide 35 mm y Aorta descendente mide 29 mm. Ateromatosis aortica y coronaria. Linfonodos mediastínicos paratraqueales levemente aumentados de tamaño hasta 10.5 mm. Esqueleto torácico sin lesiones destructivas.
Impresión diagnóstica: Signos de bronquiolitis infecciosa. Enfermedad pulmonar intersticial con elementos de fibrosis. Para evaluar progresión se sugiere control posterior a tratamiento. Cardiomegalia. Ateromatosis aortica y coronaria